TC de tórax
Hallazgos: Árbol traqueo-bronquial principal permeable. No se observa imágenes de condensación. Algunos nódulos pulmonares bilaterales de hasta 5 mm. Leve engrosamiento del intersticio axial y septal liso de predominio en lóbulos inferiores. Pericardio sin alteraciones. Derrame pleural laminar izquierdo. Corazón de tamaño normal, con relación VD/VI > 1 a expensas de leve dilatación ventricular derecha. Defecto de llene central con dilatación vascular en rama de la arteria pulmonar para el segmento basal posterior del lóbulo inferior derecho, sin cambios significativos. Grandes vasos mediastínicos de trayecto y calibre normales. Tronco de la arteria pulmonar mide 20 mm. Linfonodo retrotraqueal de 10 mm. No se observa adenopatías hiliares ni axilares. Engrosamiento parietal concéntrico del esófago distal, concordante con antecedentes. Material metálico en el esófago distal. Pequeña hernia hiatal por deslizamiento. En particular, no se observa la aparición de colecciones mediastínicas. Contenido denso intra-vesicular, nódulo visible en examen previo, que pudiese corresponder a barro biliar. Ausencia de contraste en vena mesentérica superior, en este estudio no dirigido. Secuelas de fractura clavicular derecha.
Impresión: Tromboembolismo pulmonar subsegmentario basal derecha de aspecto reciente, sin cambios. Leve dilatación ventricular derecha. Ausencia de contraste de vena mesentérica superior, que pudiera corresponder a trombosis o a artefacto. Pequeños nódulos pulmonares bilaterales, de naturaleza indeterminada. Derrame pleural laminar izquierdo. Pequeña hernia hiatal. Algunos signos de edema intersticial pulmonar.